INFORME DE TC DE TÓRAX

HALLAZGOS:
Examen técnicamente adecuado, con buena opacificación de la arteria pulmonar y sus ramas. No se observa defectos de llene sugerentes de trombos de tipo agudo ni crónico. Tronco de la arteria pulmonar aumentado de calibre, de 31 mm de diámetro. Disminución abrupta de calibre de ramas arteriales pulmonares segmentarias. Cámaras cardiacas de tamaño conservado, con relación VD/VI < 1. Restantes grandes vasos mediastínicos sin alteraciones. No se observa linfonodos mediastínicos aumentados de tamaño. Superficies pleurales y pericardio sin alteraciones. Árbol traqueo-bronquial principal permeable. Pulmones sin imágenes de condensación ni nódulos sospechosos. Opacidades en vidrio esmerilado pulmonares bilaterales de distribución difusa, que constituyen un patrón de atenuación en mosaico. Esqueleto torácico sin lesiones traumáticas ni infiltrativas evidentes. Alambres de esternotomía sin fractura.

IMPRESIÓN:
Examen sin evidencias de tromboembolismo pulmonar. Algunos signos tomográficos de hipertensión pulmonar.